Hallazgos:
Tráquea y bronquios principales permeables. Engrosamiento septal liso, difuso en ambos campos pulmonares, asociado a densidades en vidrio esmerilado mal delimitadas y engrosamiento insterticial peribroncovascular, compatibles con edema pulmonar. Linfonodos mediastínicos aumentados en número, llegando a medir hasta 11 mm de diámetro. Corazón globalmente aumentado de tamaño. Derrame pericárdico leve a moderado. Aorta de calibre normal, permeable. Arteria pulmonar de calibre normal. Derrame pleural derecho leve.

Impresión diagnóstica:
Hallazgos compatibles con edema pulmonar cardiogénico. Derrame pericárdico leve a moderado.